Tomografía computada de tórax

Hallazgos:
Examen realizado con administración de contraste oral. Se ha retirado prótesis esofágica. Sonda enteral avanzada hacia abdomen. En la pared lateral derecha del tercio distal del esófago, se observa un trayecto fistuloso con paso del medio de contraste hacia tubo de drenaje esofágico, sin extravasación de contraste hacia el peritoneo ni cavidad pleural. Se ha retirado el otro tubo de drenaje esofágico. Se ha retirado tubo de drenaje pleural derecho, persiste leve hidroneumotórax. Disminución de enfisema de partes blandas. Árbol traqueo-bronquial principal permeable con engrosamiento de las paredes bronquiales, sin cambios. Nódulo pulmonar solido (2) lobulado, el mayor de ellos ubicado en el segmento basalposterior del LII (imagen 103) mide hasta 9 mm y otro de similares características, en el mismo lóbulo de hasta 6 mm (imagen 99) Resto sin cambios significativos.

Impresión:
Control de perforación esofágica, con persistencia de trayecto fistuloso del tercio distal del esófago y tubo de drenaje esofágico. Nódulos pulmonares izquierdos de naturaleza indeterminada Leve hidroneumotórax derecha, con disminución de enfisema de partes blandas.. Resto sin cambios significativos.